TC de tórax
Hallazgos: Persiste leve engrosamiento intersticial periférico subpleural de predominio en ambas bases, asociado a escasas bronquiectasias cilíndricas por tracción, sin variación significativa respecto del control tomográfico previo. Nódulo de 5 mm en segmento basal lateral del lóbulo inferior derecho que no evidencia variación de tamaño. Nódulo de 4 mm apicoposterior del lóbulo superior derecho, sin cambios. No se han agregado áreas de condensación ni otras lesiones nodulares pulmonares. Vidrio esmerilado en segmento superior del lóbulo inferior derecho asociado a estructura vascular arterial adyacente no visible en estudio previo. No hay evidencias de derrame pleural. Corazón de tamaño normal. Arteria pulmonar de calibre conservado. Aorta de calibre normal, levemente elongada con placa de ateroma calcificadas en cayado variación de origen de tronco vasculares supraaórticos. Vena cava superior y troncos vasculares supraaórticos de calibres normales. No se identifican adenopatías mediastínicas o hiliares. Pared torácica sin lesiones. No se identifican lesiones óseas de destructivas.
Impresión: Enfermedad pulmonar intersticial difusa con discretas áreas de fibrosis en ambas bases pulmonares, que no ha variado significativamente respecto del control tomográfico previo. Pequeño nódulos pulmonares en lóbulos superior e inferior derecho, sin cambios. No se ha agregado pequeño foco de vidrio esmerilado del lóbulo inferior derecho, posiblemente inflamatorio.